TC DE TÓRAX

HALLAZGOS:
Examen técnicamente adecuado, con buena opacificación de la arteria pulmonar y sus ramas. No se observan defectos de llene en el árbol arterial pulmonar compatibles con trombos. Tronco de la arteria pulmonar mide 26 mm de diámetro. Cámaras cardiacas de tamaño conservado, con relación VD/VI < 1. Árbol traqueo-bronquial principal permeable. Pulmones adecuadamente insuflados, sin imágenes de condensación. Nódulo pulmonar de 5 mm en el segmento posterior del lóbulo superior derecho (imagen 79), se identifican otros dos pequeños nódulos de 3 mm en el segmento anterior del lóbulo superior derecho y en el lóbulo medio ( imagen 87 y 133 respectivamente). Atelectasias subsegmentarias basales derechas y en la língula. Superficies pleurales y pericardio sin alteraciones. No se observan linfonodos mediastínicos aumentados de tamaño. Acuñamiento del cuerpo vertebral de T4 y T5. Venas yugulares interna, subclavias , braquicefálica derecha y cava superior, permeables.No se logra identificar adecuada opacificación de la vena braquicefálica izquierda, la que impresiona colapsada.

IMPRESIÓN:
Examen sin evidencias de tromboembolismo pulmonar. Nódulos pulmonares derechos de naturaleza indeterminada. Atelectasias subsegmentarias basales derechas y en la língula.